TC de tórax
Descripción de hallazgos: Árbol tráqueo-bronquial principal permeable. Han aparecido numerosos nódulos pulmonares de distribución al azar en el pulmón izquierdo, los de mayor tamaño en segmento ápico posterior de 24 mm (imagen 19). Los nódulos sólidos calcificados del lóbulo superior izquierdo, descritos previamente de hasta 7 mm, persisten sin cambios. Mínimo enfisema. No se observa focos de condensación. No se observa engrosamiento ni derrame pleural. Corazón de tamaño normal. Grandes vasos mediastínicos de calibre y trayecto habituales, como variante se observa origen de la arteria vertebral izquierda en el cayado aórtico. Placas de ateroma calcificadas en el arco aórtico. Adenopatía prevascular subclavia izquierda, de hasta 11 mm. Hernia hiatal por deslizamiento. Masa de partes blandas de hasta 33 mm de diámetro mayor en el eje axial en relación al cuerpo vertebral de D3, que infiltra parcialmente la estructura ósea y compromete casi el 100% del canal medular. No se observa otras lesiones óseas de aspecto agresivo. Catéter de reservorio pectoral izquierdo, con su extremo distal en vena cava superior.
Impresión diagnóstica: Nódulos sólidos en el pulmón izquierdo, de aspecto secundario. Masa de partes blandas que infiltra el cuerpo vertebral D3 y compromete el canal medular . Adenopatía prevascular subclavia izquierda. Hernia hiatal por deslizamiento. Ateromatosis aórtica. Mínimo enfisema.